Informe de TC de tórax
Hallazgos: Tráquea y bronquios permeables. No se observan focos de condensación ni nódulos sospechosos. Pequeñas opacidades nodulares en vidrio esmerilado peribronquiales en el lóbulo medio. Bandas atelectásicas subsegmentarias en la base izquierda. No se observa derrame pleural. Aorta torácica y arteria pulmonar de calibre conservado. Placas de ateroma en la pared aórtica. Corazón aumentado de tamaño a expensas del VI. Aterosclerosis aórtica. No se observan adenopatías hiliares o mediastínicas. Estructura ósea sin lesiones destructivas o infiltrativas. Líquido libre intraabdominal perihepático.
Impresión diagnóstica: Examen sin hallazgos sugerentes de diseminación en el tórax. Pequeñas opacidades nodulares en el lóbulo medio, posiblemente inflamatorias Cardiomegalia. Líquido libre intraabdominal.